Informe de TC de tórax

Descripción de hallazgos:
Vía aérea principal permeable. Banda pleuroparenquimatosa en el segmento apical del lóbulo superior derecho, asociada a diminución de volumen, bronquiectasias por tracción e imágenes quísticas de hasta 8 mm en el parénquima pulmonar adyacente, que impresionan de aspecto cicatricial. Pequeñas atelectasias subsegmentarias basales derechas. No se identifican focos de condensación ni nódulos pulmonares mayores de 6 mm. Superficies pleurales y pericardio sin alteraciones. No se observa derrame pleural. Corazón de tamaño normal. Grandes vasos mediastínicos de trayecto y calibre normales. Ateromatosis aortocoronaria calcificada. No se observan linfonodos mediastínicos aumentados de tamaño. Esqueleto torácico sin lesiones traumáticas ni infiltrativas evidentes.

Impresión:
Banda pleuroparenquimatosa en el segmento apical de lóbulo superior derecho, de aspecto cicatricial. Finas bandas atelectásicas basales derechas. Ateromatosis calcificada aorto-coronaria .